Tomografía computada de tórax
Descripción de hallazgos: Árbol tráqueo-bronquial principal permeable. Grandes vasos mediastínicos de trayecto y calibre normales. Pulmones bien insuflados, sin imágenes de condensación ni nódulos. No se observa derrame pleural. No se observa linfonodos mediastínicos aumentados de tamaño. Corazón de tamaño normal. En ubicación paraaórtica izquierda, a nivel de T11, persiste una imagen ovalada de aspecto sólido, bien delimitada, que actualmente mide 22 x 12 mm y que no ha variado significativamente de tamaño respecto a examen previo. Ha aparecido calcificación puntiforme en su extremo craneal
Impresión diagnóstica: Nódulo sólido paraaórtico izquierdo estable en tamaño respecto a estudio previo.